TC de tórax

Hallazgos:
Árbol tráqueo-bronquial principal permeable. Sinn imágenes de condensación. No se observan nódulos pulmonares sospechosos. Dos opacidades nodulares en el LID de aspecto benigno. Grandes vasos mediastinicos de trayecto y calibre normal. No se observa derrame pleural. No se observa linfonodos mediastínicos aumentados de tamaño. Corazón de tamaño normal. Hernias de Bochdalek pequeña bilateral con contenido adiposo.

Impresión:
Examen sin hallazgos sugerentes de diseminación secundaria en el tórax.